Tomografía computada de tórax
Descripción de hallazgos: Vía aérea principal permeable. Derrame pleural bilateral, moderado a derecha y leve a izquierda. Focos de condensación en segmentos basales del lóbulo inferior derecho, posiblemente por fenomenos de atelectasia pasiva. No se identifica neumotórax. Nódulo pulmonar calcificado de 3 mm en el segmento basal posterior del lóbulo inferior izquierdo. Grandes vasos mediastínicos de calibre normal. Corazón de tamaño normal. Moderado derrame pericárdico. No se observan linfonodos mediastínicos ni hiliares aumentados de tamaño. Linfonodo calcificado hiliar izquierdo.
Impresión: Derrame pleural bilateral. Moderado derrame pericárdico. Focos de condensación en lobulo inferior derecho, posiblemente por atelectasia pasiva.